TOMOGRAFÍA COMPUTADA DE TÓRAX

HALLAZGOS:
Vía aérea central permeable. No se identifica imágenes de condensación. Ha aparecido un pequeño nódulo de 2 mm en el segmento apicoposterior del lóbulo superior izquierdo (imagen 74). Trazas de enfisema centrolobulillar. Superficies pleurales y pericardio sin alteraciones. Corazón de tamaño normal. Grandes vasos mediastínicos de calibre y trayecto conservado. Ateromatosis parcialmente calcificada del cayado aórtico y del origen de los vasos supraaórticos. Adenopatías paracardíacas y retrocrurales bilaterales de hasta 17 mm. Linfonodos prevertebrales e intercostales izquierdas, con un tejido de partes blandas a la altura de T7 de 21 mm de espesor. Persisten linfonodos y tejido de partes blandas que rodea a la tráquea y a los grandes vasos mediastínicos, sin cambios significativos en comparación con estudio previo, de 9 mm de espesor a nivel paratraqueal inferior derecho. Han aparecido múltiples adenopatías axilares y supraclaviculares izquierdas, la mayor de ellas mide 36 mm. Esqueleto torácico sin lesiones óseas traumáticas ni destructivas evidentes.

IMPRESIÓN:
Control de linfoma no Hodgkin, con aparición de múltiples adenopatías axilares izquierdas, mediastínicas bilaterales, supraclaviculares e intercostales izquierdas. Ateromatosis aórtica. Mínimo enfisema pulmonar.